Informe de TC de tórax

Descripción de hallazgos:
Árbol traqueo-bronquial principal permeable. Bronquiolectasias aisladas en segmento lingular inferior. No se observan imágenes de condensación ni nódulos sospechosos. Tenue retículo intralobulillar de distribución periférica en ambos lóbulos inferiores. Atelectasias subsegmentarias basales derechas. Superficies pleurales y pericardio sin alteraciones. Corazón de tamaño normal. Dilatación del tronco de la arteria pulmonar, mide hasta 32 mm. Resto de grandes vasos mediastínicos de trayecto y calibre normales. Ateromatosis calcificada aorto-coronaria, con compromiso de troncos supra aórticos. No se observan linfonodos mediastínicos aumentados de tamaño. Cambios degenerativos en columna dorsal, con acentuación de la cifosis dorsal. Esófago dilatado y con contenido alimentario, en su tercio medio y distal, en contexto de su patología de base. Nódulo tiroideo hipodenso izquierdo.

Impresión:
Tenue retículo intralobulillar periférico bilateral, que puede estar en contexto de enfermedad pulmonar difusa inicial. Dilatación del tronco de la arteria pulmonar, sugerente de hipertensión pulmonar. Ateromatosis aorto-coronaria.